Descripción de hallazgos: Vía aérea principal permeable. Leve engrosamiento de las paredes bronquiales y algunos fenómenos de impactación mucosa. No se observan imágenes de condensación. Opacidades focales irregulares en el segmento superior del lóbulo inferior y ápico-posterior del lóbulo superior a izquierda sin variaciones significativas. Ha aumentado de tamaño un nódulo pulmonar sólido del segmento ápico-posterior del lóbulo superior izquierdo que medía 2 mm en el estudio previo y actualmente mide 6 mm y otro ubicado en el segmento superior del LII que mide 4 mm y media 2 mm. Los otros nódulos se observan de similar tamaño que en estudio anterior. Opacidad nodular en el LSI sin cambios, No se observa derrame pleural ni neumotórax. Aorta de calibre conservado, con algunas placas de ateroma parcialmente calcificadas parietales. Como variante, origen aberrante de la arteria subclavia derecha. Tronco de la arteria pulmonar de calibre normal. Corazón de tamaño normal. Linfonodos mediastínicos hiliares de tamaño normal. Nódulo espontáneamente hiperdenso renal izquierdo de 15 mm sin cambios desde el año 2010.
Impresión diagnóstica: Aumento significativo de tamaño de dos nódulos pulmonares izquierdos. Ateromatosis cálcica aórtica.